Informe de TC de tórax

Hallazgos:
Árbol traqueo-bronquial principal permeable. Parénquima pulmonar sin imágenes de condensación. Pequeños nódulos de 2 mm en segmento apical del lóbulo superior derecho, de 3 mm en segmento anterior del LSD y de 4 mm en segmento basal lateral del LID, inespecíficos. No se observan linfonodos mediastínicos aumentados de tamaño. Corazón de tamaño normal. Pericardio sin alteraciones. Grandes vasos mediastínicos de trayecto y calibre normales. Calcificaciones parietales de aorta y sus ramas coronarias. No se observa derrame pleural. Esqueleto torácico sin lesiones destructivas.

Impresión diagnóstica:
Ateromatosis calcificada aortocoronaria.